INFORME DE TC DE TÓRAX
HALLAZGOS: Árbol tráqueo bronquial principal permeable. Pulmones adecuadamente insuflados. No se observa imágenes de condensación ni nódulos pulmonares mayores a 4 mm. Superficies pleurales sin alteraciones. No se observa derrame pleural. Pericardio fino. Corazón de tamaño normal. Grandes vasos mediastínicos de trayecto y calibre conservados. No se observa linfonodos mediastínicos aumentados de tamaño. Esqueleto torácico sin lesiones traumáticas ni infiltrativas. Reservorio de quimioterapia sobre el músculo pectoral mayor izquierdo, con extremo distal de catéter en vena cava superior. Hipoplasia de la arteria vertebral derecha, como variante anatómica.
IMPRESIÓN: Control de cáncer testicular operado, sin evidencias de diseminación torácica secundaria.